HALLAZGOS:
Árbol traqueo bronquial principal permeable. Cambios postquirúrgicos de lobectomía superior derecha. No se observa focos de condensación. Algunos nódulos pulmonares periféricos de hasta 4 mm en control, sin cambios significativos en su tamaño y características. No se observa derrame pleural o neumotórax. Superficies pleurales y pericárdica sin alteraciones. Corazón de tamaño normal. Grandes vasos mediastínicos de trayecto y calibre normales. No se observan linfonodos mediastínicos aumentados de tamaño. Mantiene 2 nódulos tiroideos derechos hipodensos de hasta 6 mm sin variación. Muy pequeña hernia hiatal por deslizamiento. Reservorio quimioterapia en región pectoral izquierda, con extremo de catéter en vena innominada. No se observan lesiones óseas traumáticas o destructivas.

IMPRESIÓN DIAGNÓSTICA:
Estabilidad de nódulos pulmonares pequeños bilaterales en control. Nódulos tiroideos derechos.